Descripción de hallazgos:
Árbol tráqueo bronquial principal permeable. No se observa imágenes de condensación ni nódulos mayores de 3 mm. No se observa linfonodos mediastínicos aumentados de tamaño. Corazón de tamaño normal. Grandes vasos mediastínicos de calibre y trayecto normal, permeables. Superficies pleurales y pericárdicas sin alteraciones. Imágenes escleróticas en cuerpos vertebrales dorsales, de aspecto no agresivo.

Impresión:
Examen sin evidencias de diseminación secundaria.